Hallazgos: Tráquea y bronquios permeables. En el segmento anterior del lóbulo superior derecho se observa un nódulo de 2.3 cm, lobulado, en el segmento lateral del lóbulo medio se observa un nódulo de 6 mm. En el segmento apico posterior del lóbulo superior izquierdo se observa un nódulo de 1 cm y otro de 1.4 cm. No se observan focos de condensación. Superficies pleurales normales. Grandes vasos de configuración y calibre conersvado. Corazón de tamaño normal. No se observan linfonodos hiliares o mediastínicos aumentados de tamaño.
Impresión diagnóstica: Nódulos pulmonares compatibles con metastasis.